Tomografía computada de tórax

Hallazgos:
Se observa condensación global del lóbulo medio y lóbulo inferior derecho, con numerosas imágenes nodulares hpodensas en su espesor de distintos tamaños y en algunas zonas confluentes. Conglomerado de adenopatías paratraqueales bilaterales con centro hipodenso, de bordes mal definidos. Imágenes similares de conglomerado adenopatías se observa en la región subcarinal. Linfonodos mediastínicos aumentados de tamaño no confluentes en el espacio perivascular y aorto pulmonares. Adenopatías hiliares izquierdas. El bronquio del lobulo infertermedio y del lòbulo inferior derecho se observan ocupados por material hipodenso que posiblemente corresponde a secreciones. Grandes vasos mediastínicos de trayecto y calibre normales. En la rama interlobar de la arteria irterlobar izquierda se observa defecto de llene que se insinúa hacia la arteria lingular y arterias segmentarias basales del lóbulo inferior izquierdo. Derrame pleural derecho de leve a moderada cuantía. En el pulmón izquierdo se observa imágenes de enfisema y densidades reticulares periféricas algunas con bronquiolectasias por tracción sugerentes de fibrosis. Masa suprarrenal izquierda sin variaciones.

Impresión diagnóstica:
Adeno- Ca avanzado con metástasis mediastínicas ipsi y contralaterales. Tromboembolismo pulmonar. Derrame pleural derecho sin evidencias categóricas de metástasis. Fibrosis pulmonar cortical de escasa cuantía y enfisema pulmonar. .